Hallazgos: Vía aérea principal permeable. Traqueostomía, bien posicionada. Enfermedad pulmonar difusa caracterizada por opacidades reticulares y en vidrio esmerilado periféricas y peribroncovasculares, sin claro gradiente craneocaudal, con bronquiolectasias por tracción, sin panalización, que ha permanecido estable respecto a estudio previo. No se observa focos de condensación ni nódulos pulmonares de aspecto sospechoso. Tampoco se observa derrame pleural. Dilatación del tronco arteria pulmonar, mide 33 mm. Extensas calcificaciones parietales aórticas y en el origen de los troncos supraaórticos. Corazón de tamaño normal. Calcificaciones coronarias extensas y en los planos valvulares aórtico y mitral. No se observa derrame pericárdico. Hernia hiatal por deslizamiento. No se identifica linfonodos mediastínicos mayores de 10 mm, algunos están calcificados. Acuñamiento del cuerpo vertebral T4. No se observa lesiones óseas infiltrativas. Secuelas de fracturas costales bilaterales. Quistes renales bilaterales.
Impresión: Enfermedad pulmonar difusa fibrosante, con patrón inconsistente con UIP, estable. Dilatación de la arteria pulmonar. Hernia hiatal. Ateromatosis aortocoronaria.